TC de tórax

Antecedentes:
Síndrome consuntivo.

Hallazgos:
Tráquea y bronquios permeables. El pulmón derecho de menor volumen que el izquierdo con segmentación normal. No se observan focos de condensación ni nódulos. Superficies pleurales normales. Desviación del mediastino a derecha. Aorta torácica y arteria pulmonar de calibre conservado. Corazón de tamaño normal. Linfonodos hiliares y mediastínicos sin alteraciones. Linfonodos cervicales inferiores y axilares normales. Estructura ósea sin lesiones destructivas o infiltrativas. Rotación en el sentido horario del cuerpo esternal y deformidad secundaria de la pared.

Impresión:
Examen sin hallazgos significativos.